Descripción de hallazgos: Árbol tráqueo-bronquial principal permeable. Grandes vasos mediastínicos de trayecto y calibre normal. Pulmones hipoinsuflados. En el parénquima pulmonar se observan finas opacidades reticulares intralobulilares, que determinan un aspecto de panal, con bronquiectasias por tracción comprometiendo la periferia de los segmentos basales de ambos lóbulos inferiores, compatible con áreas de fibrosis, que impresiona sin cambios respecto a examen previo, excepto por un pequeño foco de relleno alveolar derecho y una formación quística de 13 mm que no estaba presente previamente. No se observa derrame pleural. No se observa linfonodos mediastínicos aumentados de tamaño. Corazón de tamaño normal. Leve derrame pericárdico. Calcificaciones parietales aorticas.
Impresión: Enfermedad pulmonar intersticial con signos de fibrosis, que impresiona sin cambios significativos. Pequeña condensación con una formación quística en su espesor. Ateromatosis aórtica.